Hallazgos: Arbol tráqueo bronquial principal de calibre conservado, permeable. Grandes vasos de calibre y trayecto normales. Pulmones adecuadamente insuflados. Area de vidrio esmerilado que compromete en lóbulo superior derecho y una pequeña zona en el segmento anterior del lóbulo superior izquierdo, asociado a septos engrosados. Escaso enfisema paraseptal y centro acinar. Densidades centrolobulillares en ambos pulmones Un pequeño nódulo de 2 mm. calcificado en el segmento posterior del lóbulo superior derecho. Nódulo de 4 mm. en el segmento posterior del lóbulo superior derecho. Nódulo sólido de 4 mm. en el segmento lateral basal del lóbulo inferior izquierdo. Corazón de tamaño normal. No se observan linfonodos mediastínicos mayores a 10 mm. No se observa derrame pleural ni neumotórax.
Impresión diagnóstica: Los hallazgos descritos a nivel del parénquima pulmonar pueden estar dentro del contexto de un proceso inflamatorio-infeccioso en resolución. Leve enfisema pulmonar. Densidades centrolobulillares compatibles con bronquiolitis respiratoria del fumador. Nódulos pulmonares bilaterales de naturaleza indeterminada.